Informe de TC de tórax
Hallazgos: Adecuada insuflación pulmonar. Opacidades en vidrio esmerilado del parénquima pulmonar, de distribución periférica con bronquiectasias por tracción, sin claro predominio en el eje cráneo caudal y sin panalización. Nódulo de 6 mm diámetro adosado a la cisura menor, de similar tamaño. Nódulo de 5 mm, de aspecto sólido, en el segmento basal anterior del lobulo inferior derecho, sin cambios. Nódulo calcificado de 2 mm en el segmento póstero-basal del lóbulo inferior izquierdo, sin variaciones. No se observan focos de condensación ni masas. Han disminuido de tamaño los linfonodos previamente aumentados de tamaño en ventana aortopulmonar. El tejido tímico descrito previamente en mediastino anterior es menos evidente. Corazón y grandes de configuración normal. La aorta ascendente mide 21 mm y la descendente 17 mm. La arteria pulmonar principal mide 25 mm Engrosamiento y derrame pericárdico leve. No se observa derrame pleural ni neumotórax. Dilatación esofágica sin una masa evidente.
Impresión diagnóstica: · Enfermedad pulmonar difusa en el contexto de su enfermedad de base, posiblemente NSIP celular por el predominio de vidrio esmerilado, sin cambios significativos respecto al último control. · Aumento de calibre de la arteria pulmonar · Pequeños nódulos pulmonares de naturaleza indeterminada que no han aumentado de tamaño. · Dilatación esofágica sin una masa evidente. · Engrosamiento y derrame pericárdico leve.